Informe de TC de tórax

Hallazgos:
Árbol traqueo-bronquial principal permeable. Leve neumotórax subpulmonar derecho. Parénquima pulmonar sin imágenes de condensación ni nódulos mayores de 3 mm. Pequeñas impactación mucosa en el segmento anterior del LSD. Corazón de tamaño normal. No se observa derrame pleural. Grandes vasos mediastínicos de trayecto y calibre normales. No se observan linfonodos mediastínicos aumentados de tamaño. No se observa derrame pleural Fractura antigua del extremo distal de la clavícula izquierda. Leve enfisema de partes blanda anterior derecho.

Impresión diagnóstica:
Leve neumotórax derecho. Impactación mucosa del LSD